Tomografía computada de tórax
Descripción de hallazgos: Vía aérea principal permeable. Persiste sin cambios significativos el nódulo sólido subpleural del segmento basal lateral del lóbulo inferior izquierdo de 5 mm (imagen 240; previo 6 mm). No han aparecido nuevos nódulos. No se observa focos de condensación. Superficies pleurales y pericardio sin alteraciones. Corazón de tamaño normal. Grandes vasos del mediastino de calibre normal. No se identifica adenopatías mediastínicas. Nódulo tiroideo izquierdo hipodenso de 8 mm, sin cambios. Foco de enostosis en cuerpo y pedículo izquierdos de vértebra T3. Esqueleto torácico sin lesiones infiltrativas. Calcificaciones en región mamaria derecha sin cambios. Quistes hepáticos de hasta 12 mm. Quiste parapiélico izquierdo. Hernias de Bochdalek bilaterales, con contenido adiposo.
Impresión diagnóstica: Nódulo pulmonar basal izquierdo sin cambios significativos con respecto a estudio previo. Resto sin variaciones.